Tomografía computada de tórax
Hallazgos: Arteria pulmonar permeable y de calibre normal, al igual de remas principales y segmentarias visibles sin evidencias de TEP Importante ateromatosis Aortica. No hay adenopatias mediastínicas. Se observan opacidades centri lobulillares en lóbulo superior derecho sin imagen de condensación probablemente de origen infeccioso. Atelectasia segmentaria en lóbulo medio Granulomas calcificados basales izquierdos No hay derrame pleural.
Impresión: Examen negativo para TEP